TC DE TÓRAX

HALLAZGOS:
Árbol traqueo-bronquial principal permeable. Pulmones adecuadamente insuflados, sin imágenes de condensación. Pequeños nódulos bilaterales de hasta 5 mm, algunos de ellos subpleurales. (imágenes 65, 69, 71, 90, 105, 125) Superficies pleurales y pericardio sin alteraciones. Corazón de tamaño normal. Grandes vasos mediastínicos de trayecto y calibre normales. Algunas placas de ateroma calcificadas aórticas y coronarias. No se observan linfonodos mediastínicos aumentados de tamaño. Cambios degenerativos de columna dorsal.

IMPRESIÓN DIAGNÓSTICA:
Nódulos pulmonares de naturaleza indeterminada. Ateromatosis aorto-coronaria.